Tomografía computada de tórax

Hallazgos:
Vía aérea principal permeable. No se observan imágenes de condensación. Pequeño foco de enfisema paraseptal en el aspecto anterior del lóbulo superior izquierdo, sin cambios respecto a estudio anterior. No se observa derrame pleural ni neumotórax. Dos pequeñas placas pleurales calcificadas derechas, la mayor de ellas de 11 mm. Grandes vasos mediastínicos de trayecto y calibre conservados. Corazón de tamaño normal. No se observa el trombo ventricular derecho. Linfonodos mediastínicos de tamaño normal. Reservorio de quimioterapia en región pectoral superior izquierda, con catéter con extremo distal en vena cava superior.

Impresión:
Examen sin hallazgos sugerentes de diseminación secundaria en el tórax.